Descripción de hallazgos:
Tubo orotraqueal con extremo distal insinuado en bronquio principal derecho. Árbol traqueo-bronquial principal permeable. No se observan imágenes de condensación ni nódulos mayores de 3mm. Superficies pleurales y pericardio sin alteraciones. Corazón aumentado de tamaño. Grandes vasos mediastínicos de calibre normal. Como variantes anatómicas se identifica el origen de la arteria subclavia derecha a partir del arco aórtico con trayecto posterior al esófago y anterior a la columna vertebral, y el origen propio de la arteria carótida común derecha del arco aórtico. Atelectasia de los segmentos bibaslaes. No se observan linfonodos mediastínicos aumentados de tamaño. Esqueleto torácico sin lesiones traumáticas ni infiltrativas evidentes.

Impresión:
Cardiomegalia. Atelectasia de los segmentos bibasales. NOTA: se controla posición del tubo con radiografía portátil.